TC de tórax
Antecedentes: Sarcoidosis pulmonar en tratamiento desde hace dos años. No se cuenta con exámenes previos.
Descripción de hallazgos: Árbol traqueo-bronquial principal permeable. No se identifica foco de condensación. Patrón micronodular de distribución perilinfática difuso, bilateral y simétrico. No se identifica nódulos sospechosos. No se observa derrame pleural ni pericárdico. Corazón de tamaño normal. Grandes vasos mediastínicos de trayecto y calibre normales. Algunas placas ateromatosas en el arco aórtico. No se identifica adenopatías mediastínicas ni hiliares. No se observa lesiones en el estudio torácico.
Impresión diagnóstica: Patrón micronodular pulmonar de distribución perilinfática, compatible con diagnóstico de referencia. Leve ateromatosis aórtica.